Tomografía computada de tórax
Hallazgos: Árbol traqueobronquial principal permeable. Imagen quística aérea de 19 mm paracisural izquierda. Evaluación del parénquima pulmonar limitada por artefacto movimiento respiratorio, en este contexto de observan algunas opacidades reticulares bilaterales de distribución subpleural y periférica algo más abundantes en bases, língula y lóbulo medio. No se observa elementos de panalización. No se identifica imágenes de condensación. Nódulo sólido de 5 mm en el segmento lateral del LM (Imagen 126). Pericardio sin alteraciones. No se observa derrame pleural. Corazón de tamaño normal. Calcificación del plano de la válvula mitral. Grandes vasos mediastínicos de calibre y trayecto conservado. Aorta de trayecto tortuoso con placas de ateroma hipodensas, con algunas parcialmente calcificadas en el arco aórtico y aorta descendente. Adenopatías hiliares bilaterales, las de mayor tamaño de 15mm y 12mm a derecha e izquierda respectivamente. Adenopatía subaórtica de 12 mm. Cambios degenerativos en columna dorsal, con fractura con acuñamiento anterior de T8 y diminución de altura del la pared anterior del cuerpo vertebral de T7. Hernia hiatal por deslizamiento.
Impresión: Nódulo pulmonar derecho, de naturaleza indeterminada. Signos de enfermedad pulmonar intersticial, sin elementos de fibrosis. Considerar reevaluar una vez cedido el cuadro agudo. Adenopatías hiliares bilaterales y mediastínicas. Ateromatosis aórtica. Hernia hiatal.